TOMOGRAFÍA COMPUTADA DE TÓRAX

HALLAZGOS:
Árbol tráqueo-bronquial principal permeable. Grandes vasos mediastínicos de trayecto y calibre normal. Pulmones bien insuflados, con sombras difusas en vidrio esmerilado de predominio parahiliar bilateral ,y condensación hacia ambas bases con broncograma aéreo. No se observa derrame pleural. Linfonodos aortopulmonares y subcarinales aumentados y en conglomerados de hasta 12mm. Corazón de tamaño normal. Nódulo tiroídeo izquierdo de 10 mm.

IMPRESIÓN:
Densidades difusas compatibles con infección por germen oportunista.